Tomografía computada de tórax

Hallazgos:
Se obtiene contraste adecuado de la arteria pulmonar y sus ramas. El tronco de la arteria pulmonar se observa de calibre normal. No se observa defectos de llene sugerentes de trombo. Cámaras cardíacas de tamaño normal. Relación ventrículo derecho ventrículo izquierdo menor a uno. La aorta y sus ramas no presentan alteraciones. No se observan linfonodos mediastínicos aumentados de tamaño. Nódulo de 5 mm de diámetro en el segmento ápico-posterior del lóbulo superior izquierdo. Nódulo de 5 mm en el segmento basal ántero-medial del lóbulo inferior izquierdo. Nódulo de 3 mm de diámetro en el segmento basal posterior del lóbulo inferior izquierdo. Nódulo de 4 mm de diámetro en el segmento superior del lóbulo inferior derecho. Imagen densa poligonal de 4 mm de diámetro en el segmento lateral del lóbulo medio. Arbol traqueobronquial permeable.

Impresión:
Examen negativo para tromboembolismo pulmonar. Pequeños nódulos pulmonares bilaterales de naturaleza indeterminada.